HALLAZGOS: Árbol traqueo-bronquial principal permeable. Pequeño traqueocele en relación a la pared lateral derecha de la tráquea, sin signos de complicación. Abundante retículo y panalización, de predominio periférico, heterogéneo y que determina la presencia de abundantes bronquiectasias y bronquiolectasias por tracción. Enfisema centrolobulillar y paraseptal leve de predominio en lóbulos superiores y segmentos superiores de lóbulos inferiores, con algunas bullas de gran tamaño, la mayor a izquierda que mide 10 cm en su eje máximo, con nivel hidroaéreo y paredes engrosadas, similar a estudio previo. En el segmento apicoposterior del lóbulo superior izquierdo se observa nódulo espiculado de 18 x 6 mm, con retracción tanto del parénquima como de la pleura adyacente, sin cambios respecto estudio previo. Superior a este se observa nódulo calcificado de 4 mm de diámetro. Superficies pleurales y pericardio sin alteraciones. Corazón de tamaño normal. Calcificaciones de arterias coronarias. Grandes vasos mediastínicos de calibre y trayecto conservado. Calcificaciones parietales del arco aórtico y vasos supraaórticos. Algunos linfonodos prominentes paratraqueales altos derecho y una adenopatía paratraqueal baja derecha de 14 mm en el eje corto Esqueleto torácico sin lesiones infiltrativas ni traumáticas evidentes.
IMPRESIÓN: Enfermedad pulmonar difusa, con fibrosis avanzada, con patrón de UIP. Enfisema pulmonar. Nódulo sólido en el lóbulo superior izquierdo, sin cambios respecto a estudio previo. Se sugiere control en tres meses. Bulla prominente en el lóbulo inferior izquierdo, con signos de sobreinfección. Ateromatosis aorta coronaria.